Tomografía computada de tórax
Hallazgos: Árbol tráqueo-bronquial principal permeable. Grandes vasos mediastínicos de trayecto y calibre normales. Arteria pulmonar mide 24 mm Pulmones bien insuflados, sin imágenes de condensación. Nódulo calcificado de 3mm en segmento lateral del lóbulo medio. Mínimo enfisema. No se observa derrame pleural. Corazón de tamaño normal. Espondilosis multisegmentaria y discopatía degenerativa.
Impresión: Sin evidencia de diseminacion.